Informe de TC de tórax

Hallazgos:
Árbol tráqueo-bronquial principal permeable. Grandes vasos mediastínicos de trayecto y calibre normal. Pulmones bien insuflados, sin imágenes de condensación ni nódulos. Áreas de vidrio esmerilado bibasales y atelectasias como fenómenos hipoventilatorios. No se observa derrame pleural. No se observa linfonodos mediastínicos aumentados de tamaño. Corazón de tamaño normal. En cortes bajo de abdomen se observa una imágen litiásica en ureter izquierdo, visualizada parcialmente de 3,6 mm de diámetro, sin dilatación del sistema colector. Nefrolitiasis bilateral menores de 2 mm.

Impresión:
Examen de tórax sin hallazgos significativos. Signos de Ureterolitiasis izquierda. Nefrolitiasis bilateral.